TC DE TÓRAX

HALLAZGOS:
Estudio limitado por artefacto de movimiento respiratorio y condiciones del paciente. Significativa elevación del hemidiafragma derecho. Pulmones poco insuflados, con moderado enfisema heterogéneo, de predominio centrolobulillar en lóbulos superiores, algunos quistes subpleurales aislados hacia lóbulos inferiores, sin reconocer áreas de panalización. Atelectasia cicatricial parcial de ambos lóbulos superiores. No observo bronquiectasias. Corazón y vasos del mediastino de calibre y trayecto conservados. No observo derrame pleural ni pericárdico. Engrosamientos pleurales en forma de placas, a izquierda, con extensa calcificación. Hernia hiatal por deslizamiento. Las imágenes del abdomen superior muestran imágenes quísticas en los senos renales sugerentes de quistes parapiélicos.

IMPRESIÓN:
Moderado enfisema pulmonar. Atelectasia cicatricial parcial de los lóbulos superiores, mayor a izquierda. No se demostró evidencia de fibrosis pulmonar (examen con limitaciones técnicas). Placas pleurales calcificadas a izquierda, probablemente residuales ¿hemotórax versus derrame tuberculoso?